TC de tórax

Antecedentes clínicos:
Trasplante pulmonar. Obs neumotórax.

Hallazgos:
Pulmón trasplantado derecho de características tomográficas normales, sin focos de condensación ni nódulos mayores de 3 mm. Neumonectomía izquierda bilateral. Desviación del mediastino al lado izquierdo. Neumotórax leve en el lado izquierdo sin derrame pleural. Aorta torácica y arteria pulmonar de calibre conservado. Clips quirúrgicos en ambas regiones hiliares. Leve cantidad de líquido pericárdico. No se observan adenopatías hiliares o mediastínicas. Estructura ósea sin lesiones destructivas o infiltrativas. Suturas metálicas esternales.

Impresión diagnóstica:
Neumonectomía bilateral. Pulmón trasplantado derecho. Leve neumotórax izquierdo.